Informe de TC de tórax

Descripción de hallazgos:
Vía aérea principal permeable. Parénquima pulmonar sin focos de condensación ni nódulos. Nódulo calcificado tiroideo izquierdo. Grandes vasos mediastínicos permeables y de calibre normal. Como variante anatómica, la arteria vertebral izquierda nace del arco aórtico. Corazón de tamaño normal. No se observa derrame pericárdico ni derrame pleural. Linfonodos mediastínicos normales. Prótesis mamaria bilateral. Sin lesiones óseas de carácter agresivo.

Impresión:
Sin hallazgos significativos.